TC DE TÓRAX

DESCRIPCIÓN DE HALLAZGOS:
En el territorio vascular pulmonar no se observan defectos de llene que sugieran tromboembolismo. El diámetro de las arterias pulmonares es normal y la relación ventrículo derecho - ventrículo izquierdo es menor de 1. Tráquea y bronquios principales permeables y de calibre conservado. No se observan focos de condensación ni evidentes nódulos.

IMPRESIÓN:
Examen negativo para tromboembolismo pulmonar.